TC DE TÓRAX
HALLAZGOS: Árbol tráqueo-bronquial principal permeable. Pequeño divertículo traqueal en la pared posterior de 2 mm. Pulmones adecuadamente insuflados, no se observa focos de condensación ni derrame pleural. Nódulo pulmonar sólido de 3 mm en el lóbulo inferior izquierdo (imagen 89), pequeño nódulo de 2 mm en lóbulo superior derecho (imagen 65, en lóbulo medio de 3 mm (imagen 74), este últimocorresponder a linfonodo. Superficie pericárdica sin alteraciones. Corazón de tamaño normal. Grandes vasos mediastínicos de calibre y trayecto conservado. Tronco de la arteria pulmonar mide 26 mm. Linfonodos mediastínicos aumentados de tamaño. Tiroides sin alteraciones. Esqueleto torácico sin lesiones traumáticas ni infiltrativas. Incipiente espondilosis.
IMPRESIÓN: Pequeños nódulos pulmonares de naturaleza indeterminada, con mayor probabilidad benignos.